Informe de TC de tórax
Hallazgos: Árbol tráqueo-bronquial principal permeable. Nódulo solido de 4 mm en segmento posterior del LSD (imagen 35), nódulo de 3 mm en segmento anterior del LSD (imagen 92), nódulo solido de 2 mm en segmento superior del LII (imagen 101), nódulo solido de 5 mm de márgenes poco definidos en el segmento basal medial del LID (imagen 197), de 5 mm en el segmento basal anteromedial del lóbulo inferior izquierdo (190) y otro en el segmento basal lateral del LII (imagen 179), todos sin cambios respecto a examen anterior. Se ha hecho evidente un nódulo sólido subpleural en el segmento basal lateral del LID, mide 10 mm (imagen 219). Superficies pleurales y pericardio sin alteraciones. No se observa focos de condensación, derrame pleural ni neumotórax. Vasos mediastínicos de calibre normal. Arteria subclavia derecha aberrante, con calcificaciones en su origen. Algunas calcificaciones parietales aórticas. No se observa linfonodos mediastínicos aumentados de tamaño. Corazón de tamaño normal. Espondilosis dorsal. No se observa lesiones óseas destructivas. Reservorio de quimioterapia con extremo distal en vena cava superior.
Impresión diagnóstica: Aparición de un nódulo pulmonar sólido en el lóbulo inferior derecho. Restantes nódulos pulmonares estables respecto a estudio previo. Ateromatosis en aorta y subclavia derecha.